TC DE TÓRAX
ANTECEDENTES CLÍNICOS: Mesotelioma etapa IV. Se compara con Angiotc de junio de 2017.
HALLAZGOS: Vía aérea principal permeable. No se observa focos de condensación ni nódulos pulmonares sospechosos. Algunos engrosamientos pleurales nodulares a derecha, de discreto mayor tamaño en el lóbulo superior, han aumentado de 5 a 6 mm de espesor. También se observa un engrosamiento pleural basal izquierdo, de 10 mm de espesor, que ha permanecido estable, asociado a líquido laminar. Derrame pleural laminar en el seno costofrénico posterior derecho, menor que en examen previo. Grandes vasos mediastínicos permeables y de calibre normal. Corazón de tamaño normal, no se observa derrame pericárdico. Reservorio de quimioterapia en tejido subcutáneo pectoral derecho, con extremo distal del catéter en vena cava superior. No se observa adenopatías mediastínicas ni hiliares. Pequeña hernia hiatal por deslizamiento. Tiroides aumentada de tamaño, con grandes nódulos bilaterales hipodensos, sin cambios. Esqueleto torácico sin lesiones infiltrativas.
IMPRESIÓN: Engrosamientos pleurales bilaterales, de discreto mayor tamaño a derecha, concordantes con antecedentes. Disminución del derrame pleural bilateral. Bocio nodular.